Tomografía computada de tórax
Descripción de hallazgos: Tráquea y bronquios principales permeables. Tubo traqueal bien posicionado. Pulmones poco insuflados con fenómenos de atelectasia en ambas bases, múltiples nódulos pulmonares bilaterales que no han variado significativamente, en el lóbulo superior derecho presenta cavitación. No se han agregado lesiones pulmonares nuevas. No se reconoce derrame pleural. Corazón y vasos mediastínicos de calibre y trayecto conservado, no hay alteraciones aórticas ni evidencias de tromboembolismo central. Corazón aumentado de tamaño. Laminar derrame pericárdico. Sonda enteral por esófago torácico con extremo distal dirigido hacia el abdomen. Resto sin variación significativa.